TC de tórax

Hallazgos:
Árbol tráqueo-bronquial principal permeable. Pulmones bien insuflados, sin imágenes de condensación. Nódulo de 9 mm., ubicado en segmento basal anterior de LID, sólido y con bordes espiculados. Otros múltiples nódulos pulmonares de entre 2 y 5 mm, la mayoria subpleurales. No se observa derrame pleural. Grandes vasos mediastínicos de trayecto y calibre normal. Tronco de arteria pulmonar mide 20 mm. Placas ateromatosas cálcicas aorticas. Corazón aumentado de tamaño, con aumento de tamaño de aurícula izquierda. Engrosamiento válvula mitral. No se observa linfonodos mediastínicos aumentados de tamaño. Lipoma subcutáneo en pared torácica inferior izquierda.

Impresión:
Nódulo pulmonar sospechoso en segmento basal anterior de LID. Múltiples nódulos pulmonares de aspecto benigno. Cardiomegalia, signos de valvulopatia mitral.